TC de tórax
Descripción de hallazgos: Árbol tráqueo-bronquial principal permeable. Grandes vasos mediastínicos de trayecto y calibre normal. Pulmones bien insuflados, sin sombras de condensación ni nódulos. No se observa derrame pleural. Se observa linfonodo paratraqueal de 11 mm de diámetro, pretraqueal de 11 mm de diámetro y otro hiliar izquierdo de 12 mm de diámetro. Linfonodo hiliar derecho parcialmente calcificado. Corazón de tamaño normal. El esófago se observa dilatado, con menisco de aire en tercio superior, con contenido denso que se extiende desde región faríngea hasta el cardias.
Impresión: Imagen compatible con hematoma mural esofágico